Tomografía computada de tórax

Hallazgos:
Tráquea y vía aérea central permeable de calibre normal. Extenso foco de consolidación, que compromete lóbulo superior e inferior izquierdos. No observo áreas de cavitación. Derrame pleural izquierdo de leve cuantía. Corazón de tamaño normal, arteria pulmonar se encuentra dilatada, alcanzando 32 mm. Aorta torácica de calibre normal, con algunas calcificaciones en el segmento ascendente y el arco. Ganglios mediastínicos prevasculares paratraqueales inferiores y en hilio pulmonar izquierdo aumentados de tamaño, hasta 10 mm, no confluentes, En campo pulmonar derecho se reconoce enfisema leve. Incidentalmente se observa un nódulo hipodenso en el lóbulo tiroideo izquierdo.

Impresión diagnóstica:
Extenso foco neumónico que comprometen el campo pulmonar izquierdo. Adenopatías mediastínicas reactivas. Leve derrame pleural izquierdo en este mismo contexto. Pequeño nódulo tiroideo. Se sugiere controlar.